TC de tórax
Antecedentes: Neoplasia de vejiga.
Hallazgos: Vía aérea permeable y de calibre conservado. No se observan focos de condensación. Nódulo 4 mm en el lóbulo inferior derecho (imagen 196). Nódulo de 3 mm en el lóbulo inferior izquierdo (imagen 211). El nódulo de 5 mm basal posterior izquierdo (imagen 247). Granuloma calcificado en el lóbulo inferior derecho. Pleura normal. Aorta de trayecto y calibre conservado. Placas de calcio en la pared aórtica. Escasas calcificaciones coronarias. Arteria pulmonar de calibre normal. Corazón normal. Linfonodos hiliares y mediastínicos de tamaño normal. Ganglio subcarinal e hiliares derechos calcificadas. Esófago de grosor normal. Tiroides pequeña, heterogénea y con una calcificación gruesa en el lóbulo izquierdo. Estructura ósea sin lesiones.
Impresión: Nódulos pulmonares inespecíficos que pueden corresponder a localizaciones secundarias. Aterosclerosis aórtica y coronaria.